Informe de TC de tórax

Descripción de hallazgos:
Tráquea y bronquios principales permeables. En el parénquima pulmonar se visualiza un nódulo de 2 mm del segmento lingular superior, sólido y varias opacidades nodulares en vidrio esmerilado, observando dos de 4 mm cada una en el segmento anterior del lóbulo superior izquierdo y una de 8 mm en el segmento ápico posterior de este mismo lóbulo. No observo masas pulmonares. La aorta y la arteria pulmonar son de calibre normal. Defectos lineales de llene compatibles con tromboembolismo, comprometiendo las ramas basal medial del lóbulo inferior derecho, anterior y posterior del lóbulo superior derecho, compatible con tromboembolismo. Corazón de tamaño normal. La arteria pulmonar de calibre normal a nivel del tronco. No hay derrame pleural ni pericárdico. La tiroides muestra un voluminoso nódulo sólido quístico del lóbulo izquierdo.

Impresión:
Tromboembolismo pulmonar sin signos de sobrecarga del ventrículo derecho. Pequeños nódulos en vidrio esmerilado y un nódulo sólido del lóbulo superior izquierdo de aspecto indeterminado, se sugiere controlar. Nódulo tiroideo izquierdo.